Hallazgos:
Árbol tráqueo-bronquial principal permeable. Tubo endotraqueal bien posicionado. Enfisema centrolobulillar de predominio en ambos lóbulos superiores. Opacidades en vidrio esmerilado de predominio central con aspecto de edema cardiogénico. Leve derrame pleural bilateral. Condensación del lóbulo inferior derecho. Condensación-atelectasia en lóbulo inferior izquierdo. Linfonodos mediastínicos aumentados de tamaño. Corazón aumentado de tamaño, a expensas del ventrículo izquierdo. Grandes vasos mediastínicos de trayecto y calibre normal. Ateromatosis calcica aorta torácica, placas de superficie irregular en aorta descendente. Calcificación moderada de la válvula aortica. Sonda enteral con extremo distal en abdomen. Catéter venoso central yugular derecho con extremo distal en vena cava superior.

Impresión:
Signos de edema pulmonar. Foco de condensación basal derecho y condensación-atelectasia basal izquierda. Leve derrame pleural bilateral. Enfisema centrolobulillar. Esclerosis valvular aortica y ateromatosis del arco y porcion descentente.